Descripción de hallazgos: Árbol traqueo bronquial principal permeable. Signos de lobectomía superior derecha y segmentectomía del LM, asociado a cambios post quirúrgicos y bandas atelectásicas cicatriciales en pulmón izquierdo principalmente en la língula y LII. No se observan imágenes de condensación ni neumotórax. Numerosos nódulos sólidos pulmonares principalmente en pulmón izquierdo, no visibles en examen anterior, de reciente aparición. P.ej. nódulo de 7 mm en la língula (Imagen 85), nódulo de 6 mm LII (imagen 87), nódulos de entre 3 y 5 mm LSI (imagen 47, 49,50, 60, 85 Derrame pleural de aspecto loculado en el hemitórax derecho, principalmente ubicado en el aspecto anterior de LM, intercisural y base pulmonar derecha. No se observa derrame pericárdico. Corazón de tamaño normal. Grandes vasos del mediastino de calibre y trayecto conservado. No se observa linfonodos aumentados en el mediastino. No se observan lesiones destructivas en el esqueleto torácico.
Impresión: Nódulos pulmonares nuevos de aspecto secundario. Cambios post quirúrgicos torácicos bilaterales. Derrame de aspecto loculado derecho.